Hallazgos:
Árbol tráqueo-bronquial principal permeable. Grandes vasos mediastínicos de trayecto y calibre normal. Atelectasia cicatricial del segmento anterior del lóbulo superior derecho. Patrón de atenuación en mosaico en ambos pulmones, que se acentúa en imágenes en espiración. Se asocia a signos de enfermedad de la vía aérea (bronquiectasias cilíndricas y varicosas, nodulos centrolobulillares e imágenes de impactación mucosa). Broncocele en segmento lingular inferior, con contenido hiperdenso. Nódulos calcificados en segmentos basales del LID. No se observa derrame pleural. Numerosos linfonodos mediastínicos, menores de 10 mm en el eje menor. Ateromatosis cálcica en aorta, segmento proximal de vasos cervicales y coronarias. Calcificaciones de tronco celiaco y sus ramas, de arteria mesentérica superior, arterias renales. Corazón aumentado de tamaño. Derrame pericárdico de moderada cuantía.

Impresión diagnóstica:
Hallazgos descritos son compatibles con enfermedad de la vía aérea pequeña (bronquiolitis constrictiva). La presencia de bronquiectasias y broncocele con contenido hiperdenso hace necesario plantear la posibilidad de aspergillosis broncopulmonar alérgica. Opacidades nodulares en vidrio esmerilado de carácter inespecífico. Derrame pericárdico. Ateromatosis cálcica de la aorta, coronarias y segmento proximal de principales vasos.